Descripción de hallazgos: Los pequeños nódulos pulmonares no han variado de tamaño. No se han agregado nuevos nódulos pulmonares. El árbol traqueobronquial se observa permeable. Las estructuras vasculares mediastínicas no presentan alteraciones. No se observan linfonodos mediastínicos aumentados de tamaño. Linfonodos axilares bilaterales aumentados de tamaño sin cambios con respecto a examen previo. No se observan lesiones óseas.